Tomografía computada de tórax
Hallazgos: Se logra adecuado contraste a nivel de arteria pulmonar y ramas segmentarias. No se observan defectos de llene sugerentes de trombos. Arteria pulmonar a nivel de la bifurcación de calibre aumentado, mide 33 mm, de mayor magnitud que examen previo. Restantes grandes vasos mediastínicos de trayecto y calibre normal. Cámaras cardiacas de tamaño normal. Árbol tráqueo-bronquial principal permeable. Traqueomegalia. Múltiples bronquiectasias varicosas bilaterales de predominio derecho y bibasal, algunas de las cuales muestran impactaciones mucosas. Hipoinsuflación del pulmón derecho con hiperinsuflación compensatoria del izquierdo. Atenuación en mosaico difusa, en relación a las bronquiectasias. Múltiples nódulos centrolobulillares multifocales en pulmón izquierdo, adoptando aspecto de árbol en brote. No se observa derrame pleural. No se observa linfonodos mediastínicos aumentados de tamaño.
Impresión: Examen negativo para tromboembolismo pulmonar. Traqueomegalia y bronquiectasias bilaterales, algunas con impactaciones mucosas. Signos de enfermedad de la vía aérea pequeña, de probable etiología inflamatorio infecciosa. Dilatación de la arteria pulmonar, de mayor magnitud.